TOMOGRAFÍA COMPUTADA DE TÓRAX
HALLAZGOS: Árbol traqueo-bronquial principal permeable. Múltiples opacidades nodulares centrolobulillares bilaterales de predominio en los segmento basales y en el LM, con algunas imágenes de árbol en brote, de mayor cuantía que en examen previo, asociado a pequeños focos nodulares de condensación en el segmento lateral del lóbulo medio y anterior del lóbulo superior derecho. Atelectasias subsegmentarias en el segmento medial del lóbulo medio y en el segmento lingular superior del LSI. Quiste pulmonar de paredes finas levemente retráctil en segmento superior del lóbulo inferior izquierdo sin cambios. Superficies pleurales y pericardio sin alteraciones. Corazón de tamaño normal, leve derrame pericárdico. sin cambios. Grandes vasos mediastínicos de trayecto y calibre normal, No se observan adenopatías mediastínicas, supraclaviculares, ni hiliares Glándula tiroides de aspecto heterogéneo.
IMPRESIÓN DIAGNÓSTICA: Progresión de los signos de bronquiolitis y aparición de pequeños focos nodulares de consolidación respecto a estudio previo.